TC de tórax
Hallazgos: Adecuada expansión de ambos campos pulmonares. El parénquima pulmonar es de densidad normal. La opacidad irregular de la base pulmonar izquierda en este estudio se corresponde con un pequeño foco de condensación en el ángulo cardiofrénico izquierdo que muestra un patrón perilobular y algunos bronquiolos dilatados en su espesor. En el aspecto dorsal del lóbulo inferior derecho y en situación subpleural se observa una banda parenquimatosa densa que no desaparece con los cortes en prono. Nódulo de 4 mm en el segmento posterior del lóbulo superior derecho. Nódulo de 2 mm en el segmento apical del lóbulo inferior derecho. Nódulo de 2 mm en el segmento ápico-posterior del lóbulo superior izquierdo. Nódulo de 2 mm en el segmento lingular inferior. No se observan linfonodos mediastínicos mayores de 10 mm. Vasos mediastínicos de calibre y trayecto normales. Cámaras cardiacas de tamaño normal. No se observa derrame pleural ni pericárdico.
Impresión: Nódulo pulmonar izquierdo visto en radiografía de tórax se corresponde con imagen en el ángulo cardiofrénico izquierdo que podría corresponder a un foco de neumonia organizada o bien a una atelectasia subsegmentaria. Nódulos pulmonares bilaterales de naturaleza indeterminada. Aumento de densidad en vidrio esmerilado subpleural del lóbulo inferior derecho que podría corresponder a una zona de hipoventilación crónica.